Tomografía computada de tórax

Hallazgos:
Árbol traqueo-bronquial principal permeable. Secreciones mucosas en tráquea. Atelectasia parcial pasiva del lóbulo inferior izquierdo. Atelectasias lineales de lóbulo inferior derecho. Nódulo pulmonar calcificado de 4 mm en segmento basal lateral derecho (imagen155). No se observa derrame pleural. Calcificación focal de la pleura (imagen 180). Corazón de tamaño normal. Pericardio sin alteraciones. Grandes vasos mediastínicos de trayecto y calibre normales. No se observan linfonodos mediastínicos aumentados de tamaño. Tenues de lesiones líticas en columna dorsal. Ascenso diafragmático izquierdo.

Impresión diagnóstica:
Ascenso diafragmático izquierdo. Atelectasia parcial de lóbulo inferior izquierdo. Lesión osteolíticas dorsales.